Tomografía computada de tórax

Hallazgos:
Examen técnicamente adecuado, con buena opacificación de la arteria pulmonar y sus ramas. No se observan defectos de llene en el árbol arterial pulmonar compatibles con trombos. El tronco de la arteria pulmonar mide 23 mm de diámetro. Aumento del tamaño cardiaco. Relación VD-VI menor a 1. Aorta torácica de calibre normal. Linfonodos mediastínicos de hasta 10 mm de diámetro menor. Discreto derrame pericárdico. Derrame pleural bilateral moderado a derecha y leve a izquierda con atelectasia pasiva de segmentos más basales. Vía aérea principal permeable. Engrosamiento del intersticio axial peribroncovascular y periférico con septos engrosados. En ambos lóbulos inferiores y lóbulo medio se observa focos de relleno alveolar en vidrio esmerilado y focos de condensación parcheados, probablemente en el contexto de edema alveolar. Imagen hipodensa de bordes corticados de 11 mm en el cuerpo vertebral T11, de aspecto no agresivo.

Impresión diagnóstica:
Examen sin evidencias de tromboembolismo pulmonar. Signos de edema pulmonar agudo asociado a cardiomegalia, derrame pleural bilateral y discreto derrame pericárdico.